Descripción de hallazgos:
Árbol tráqueo-bronquial principal permeable. Grandes vasos mediastínicos de trayecto y calibre normal. Calcificación parietal del arco aórtico. Pulmones bien insuflados. Se observan tenues opacidades en vidrio esmerilado en el segmento anterior del lóbulo superior derecho, segmento basal medial del lóbulo inferior derecho, segmento anterior y posterior del lóbulo superior izquierdo y segmento lingular del lóbulo superior izquierdo. Escaso derrame pleural derecho. No se observa linfonodos mediastínicos aumentados de tamaño. Corazón de tamaño normal. No se observan lesiones del esqueleto torácico.

Impresión:
Tenues opacidades bilaterales en vidrio esmerilado, de distribución en parche cuya naturaleza no es posible precisar ¿cuadro infeccioso incipiente? ¿focos de hemorragia alveolar?.